Descripción de hallazgos:
Árbol traqueobronquial principal permeable. Parénquima pulmonar sin imágenes de condensación. Nódulo sólido de 3 mm en el segmento posterior del LSD (imagen 146). No se observa nódulos pulmonares de carácter sospechoso. Cisura accesoria del lóbulo superior izquierdo, como variante anatómica Superficies pleurales y pericardio sin alteraciones. Corazón de tamaño normal. Grandes vasos mediastínicos de trayecto y calibre normales. Leve ateromatosis cálcica del arco aórtico y aorta descendente. No se observa linfonodos mediastínicos aumentados de tamaño. Secuelas de fracturas costales bilaterales. Lesión lítica de aspecto no agresivo en la 4ª costilla izquierda a nivel de la línea media axilar. Pequeñas imágenes hipodensas en el esqueleto axial, inespecíficas.

Impresión:
Ateromatosis cálcica de la aorta leve.